Descripción de hallazgos:
Tráquea y bronquios centrales permeables. Foco de condensación del lóbulo inferior izquierdo, sin áreas de cavitación ni necrosis. Atelectasia pasiva de segmentos basales de lóbulo inferior derecho. Aorta y arteria pulmonar de calibre normal. Calcificación en el arco aórtico. Corazón de tamaño conservado. No hay alteraciones del pericardio. No observo adenopatías mediastínicas, hiliares ni supraclaviculares.

Impresión diagnóstica:
Foco de condensación en lóbulo inferior izquierdo.